INFORME DE TC DE TÓRAX
ANTECEDENTES CLÍNICOS: Cáncer de ovario operado en diciembre de 2019, quimioterapia, se cuenta con examen de junio para comparar.
HALLAZGOS: Vía aérea principal permeable. No se observa condensaciones ni nódulos pulmonares. Bandas atelectásicas basales derechas. No se observa derrame pleural ni nódulos pleurales. Grandes vasos mediastínicos permeables y de calibre normal. Corazón de tamaño normal, no se observa derrame pericárdico. Tiroides aumentada de tamaño, con pequeños nódulos hipodensos bilaterales. Reservorio de quimioterapia en pared torácica anterior derecha, con extremo de catéter en vena cava superior. No se observaron adenopatías ni lesiones óseas de carácter agresivo.
IMPRESIÓN DIAGNÓSTICA: Sin evidencias de diseminación torácica. Bocio.